TC de tórax

Descripción de hallazgos:
Arbol tráqueo-bronquial principal permeable. No se observa focos de condensación ni nódulos pulmonares mayores de 4 mm. Imagen quística pulmonar de 6 mm en el segmento posterior del lóbulo superior derecho, sin cambios. Tenue vidrio esmerilado en región posterior del segmento superior del lóbulo inferior derecho, que disminuye parcialmente luego de adquisición de imágenes en prono. Leve engrosamiento pleural apical bilateral, sin cambios. No se observa derrame pleural. Grandes vasos mediastínicos permeables, con placas de ateroma en aorta descendente. Saliente de perfil sacular en el aspecto ínfero-lateral del arco aórtico, sin cambios. Corazón de tamaño normal. No se observan linfonodos mediastínicos ni hiliares mayores a 10 mm. Reservorio subcutáneo pectoral derecho con catéter con extremo distal en aurícula derecha. Esqueleto torácico sin lesiones líticas. Leve espondilosis dorsal. Hidronefrosis bilateral mayor a izquierda.

Impresión:
Examen sin signos de diseminación secundaria intratorácica. Estudio sin cambios respecto a examen previo.